TC DE TÓRAX
HALLAZGOS: Traquea y bronquios principales permeables. Nódulo polilobulado del segmento posterior del lóbulo superior derecho, de 9 mm, permanece estable. Nódulo de 7 mm basal lateral del lóbulo inferior izquierdo permanece estable. No se observa nuevos nódulos. No hay derrame pleural ni pericárdico. Corazón y vasos del mediastino de calibre y trayecto normal. No observo lesiones óseas sospechosas. Reservorio de quimioterapia en pared torácica superior izquierda, con extremo distal de catéter en vena cava superior.
IMPRESIÓN: Nódulos pulmonares estables.